Descripción de hallazgos: Árbol traqueobronquial principal permeable. En este control con cánula de traqueostomía con extremo distal a 45 mm de la carina. Se han sumado áreas en vidrio esmerilado en los lóbulos superiores, tanto periféricas como peribroncovasculares, asociadas a dilatación bronquiolar. Atelectasia que compromete casi la totalidad del LID y parcialmente el LII, también asociadas a dilatación bronquial. Derrame pleural bilateral, de cuantía moderada a derecha y leve a izquierda. Corazón de tamaño normal. No se observa derrame pericárdico. Grandes vasos mediastínicos permeables y de calibre normal. Catéter de inserción periférica izquierdo y catáter yugular derecho de doble lumen con extremos distales en vena cava superior. No se observan linfonodos mediastínicos aumentados de tamaño. Esqueleto torácico sin lesiones de aspecto agresivo. Lesión mamaria izquierda de similar tamaño, presenta disminución densidad, cercana al líquido, tiene bordes menos definidos y se rodea de aumento de atenuación del tejido adiposo. Se agrega una lesión satélite lateral de 16 mm de densidad de partes blandas. Sonda enteral avanzada a abdomen. Pequeños nódulos hipodensos tiroideos.
Impresión diagnóstica: Nuevos focos de vidrio esmerilado en lóbulos superiores, que puede ser de origen inflamatorio. Atelectasia de lóbulos inferiores, mayor a derecha. Derrame pleural derecho moderado e izquierdo leve, mayor que en estudio previo. Disminución de densidad de la lesión mamaria izquierda, concordante con la evolución de un hematoma, descrito en exámenes anteriores.